TOMOGRAFÍA COMPUTADA DE TÓRAX
HALLAZGOS: Vía aérea central permeable, con secreciones en el lumen de la traquea y bronquio fuente derecho. Condensación y atelectasia parcial de los lóbulos inferiores. Pequeños focos de relleno alveolar peribroncovasculares bilaterales asociados a opacidades en vidrio esmerilado de predominio central. Leve derrame pleural bilateral, algo mayor a derecha. No se observa neumotórax. Grandes vasos mediastínicos de calibre y trayecto conservados. Corazón de tamaño normal. Formación nodular hipodensa en el septum interventricular con engrosamiento a este nivel. Linfonodos mediastínicos de tamaño normal. Edema del mediastino. Leve edema del tejido adiposo del mediastino. Tubo traqueal con extremo a aproximadamente 27 mm de la carina. Catéter venoso yugular derecho con extremo en vena cava superior. Sonda enteral con extremo infradiafragmático.
IMPRESIÓN: Condensación y atelectasia parcial de los lóbulos inferiores. Algunas opacidades en vidrio esmerilado y de relleno alveolar bilaterales inespecíficos que podrían ser de naturaleza inflamatoria. Leve derrame pleural bilateral.